Hallazgos: Árbol tráqueo-bronquial principal permeable. Grandes vasos mediastínicos de trayecto y calibre normal. Pulmones bien insuflados, sin sombras de condensación Nódulo de 4,5 mm de diámetro en el segmento superior del lobulo inferior derecho. Nódulo calcificado de 2 mm en el segmento lateral del lóbulo medio. Nódulo calcificado de 3 mm en el segmento posterior del lóbulo superior derecho. Los nódulos mencionados no han variado respecto a TAC previo disponible. No se observa derrame pleural. No se observa linfonodos mediastínicos aumentados de tamaño. Corazón de tamaño normal.
Impresión: Nódulo pulmonar de naturaleza indeterminada en el lobulo inferior derecho, estable. Nódulo pulmonar calcificado de características benignas.